TC de tórax
Hallazgos: Vía aérea central principal permeable. No han aparecido focos de condensación. Disminución de las esacasas opacidades peribroncovasculares centrales en segmento superior del LID y prácticamente se han resuelto las del segmento del LSD. Persisten las atelectasias bibasales asociadas a moderado derrame pleural bilateral, sin cambios significativos. No se observan signos de loculación del derrame. Persiste el engrosamiento liso bilateral de los septos de aspecto congestivo. Pericardio fino, con leve cantidad de líquido, no significativo. Corazón de tamaño conservado. Grandes vasos mediastínicos de calibre normal. Placas calcificadas aórticas, coronarias y en troncos supraaórticos. Adenopatía epipericárdicoa derecha de 8 mm, inespecífica, sin cambios. No identifico otras adenopatías mediastínicas. Esqueleto torácico sin lesiones agresivas. Persisten similares los cambios edematosos de las partes blandas de la pared abdominal posterolateral.
Impresión: Estudio hallazgos sugerentes de neumonía. Signos de congestión pulmonar y escasas opacidades peribronquiales que pueden ser de origen congestivo dado su evolución. Moderado derrame pleural bilateral, de similar cuantía. Ateromatosis aortocoronaria y de troncos supraaórticos. Cambios edematosos de la pared abdominal. Resto sin cambios.